Hallazgos:
Árbol traqueo-bronquial principal permeable. No se observan imágenes de condensación ni nódulos sospechosos. Atelectasias subsegmentarias en lóbulo medio y en ambos lóbulos inferiores mayores en base derecha. Leve-moderado derrame pleural derecho. Pericardio fino, sin derrame. Grandes vasos mediastínicos de trayecto y calibre normal. Tronco de la arteria pulmonar de 20 mm de diámetro. Corazón de tamaño normal. Pequeñas adenopatías retrocrurales, paraesofágicas y del ligamento pulmonar. No se observan linfonodos mediastínicos ni hiliares mayores de 10 mm. No se identifican lesiones óseas traumáticas ni destructivas en el esqueleto torácico.

Impresión:
Leve a moderado derrame pleural derecho. Pequeñas adenopatías periesofágicas, retrocrurales y del ligamento pulmonar, indeterminadas.